TC de tórax

Descripción de hallazgos:
Tráquea y bronquios permeables, de calibre normal. Parénquima pulmonar de estructura normal, sin focos de condensación ni nódulos sospechosos. Superficies pleurales normales, sin derrame. Grandes vasos del mediastino de trayecto y calibre normal. Corazón de tamaño normal. No se observan adenopatías hiliares o mediastínicas. No se identifican lesiones óseas destructivas o infiltrativas.

Impresión:
Examen sin hallazgos sugerentes de diseminación en el tórax.